Hallazgos: Tráquea y bronquio fuentes permeables. Tubo traqueal a 20 mm de la carina. El bronquio lobar inferior izquierdo se encuentra ocluido por contenido hipodenso, posiblemente secreciones, que se extienden a los bronquios segmentarios y subsegmentarios de dicho lóbulo. Severo derrame pleural izquierdo loculado. Leve derrame pleural a derecha, sin signos de complicación. asociado a atelectasia de ambos lóbulos inferiores y de parte de los lóbulos medio y superior izquierdo. Atelectasia de gran parte del pulmón izquierdo, encontrándose ventilado sólo el segmento anterior del lóbulo superior. Condensación y atelectasia del segmento posterior de lóbulo superior y de tofo el lóbulo inferior a derecha. Corazón de tamaño conservado. No se observa derrame pericárdico. Grandes vasos mediastínicos permeables con el tronco de la arteria pulmonar aumentado de calibre de 33 mm. Catéteres venosos yugulares bilaterales con sus extremos en la vena cava superior. No se observa linfonodos mediastínicos aumentados de tamaño. Tiroides heterogénea, de aspecto nodular. No se observa lesiones óseas destructivas.
Impresión: Severo derrame pleural loculado a izquierda y leve a derecha. Atelectasia del pulmón izquierdo según lo descrito, con signos de obstrucción bronquial por secreciones del lóbulo inferior. Focos de condensación y atelectasia pulmonares derechos. Aumento de calibre del tronco de la arteria pulmonar.